DESCRIPCIÓN DE HALLAZGOS: Vía aérea principal permeable. No se observan imágenes de condensación. Pequeño nódulo pulmonar de 3 mm en segmento anterior del lóbulo superior izquierdo, sin cambios respecto a examen previo. En la actualidad, no se identifica el nódulo descrito en el lóbulo superior derecho. No se observa derrame pleural ni neumotórax. Grandes vasos mediastínicos de trayecto y calibre normales. Corazón de tamaño normal, con una saliente sacular en la pared libre del ventrículo derecho. Linfonodos mediastínicos e hiliares de tamaño normal. Reservorio de quimioterapia en pared torácica anterior izquierda con catéter con extremo en vena cava superior.
IMPRESIÓN: Pequeño nódulo pulmonar izquierdo, de naturaleza indeterminada, estable en tamaño.